INFORME DE TC DE TÓRAX
HALLAZGOS: En el pulmón derecho se observan cuatro pequeños nódulos y en el izquierdo dos, no mayores de 3 mm. Dos de ellos se ubican en el lóbulo superior, uno en la cisura mayor, que posiblemente corresponda a un linfonodo y otro en el segmento lateral del lóbulo inferior derecho. A izquierda los dos nódulos se ubican en el lóbulo superior. No se observan signos de compromiso intersticial ni focos de condensación. En el mediastino los grandes vasos tienen configuración y calibre normal. No se observan linfonodos hiliares o mediastínicos aumentados de tamaño. Corazón de tamaño conservado. No se identifican lesiones óseas.
IMPRESIÓN: Pequeños nódulos pulmonares de aspecto tomográfico indeterminado. Se sugiere control en tres meses.